Hallazgos:
Tráquea y bronquios principales permeables. Pulmonares adecuadamente insuflados. El pulmón derecho presenta múltiples nódulos centrolobulillares y opacidades parenquimatosas con morfología de árbol en brote, de predominio en los lóbulos superior y segmento superior del lóbulo inferior derechos . Además, se identifican múltiples nódulos, dos de ellos cavitados, el de mayor tamaño ubicado en el segmento apical y mide 32 mm. En el pulmón izquierdo no se identifican condensaciones ni nódulos mayores de 4 mm. Pleuras y pericardio sin alteraciones. Corazón de tamaño normal. Grandes vasos mediastínicos de calibre y trayecto normales. Adenopatías hiliares derechas de hasta 12 mm. No se identifican linfonodos mediastínicos mayores de 10 mm. No se observan lesiones óseas traumáticas ni destructivas.

Impresión:
Compatible con compromiso inflamatorio-infeccioso del pulmón derecho, con dos nódulos cavitados. Considerar tuberculosis como primera posibilidad diagnóstica.